HALLAZGOS: Vía aérea principal permeable. Trazas de enfisema pulmonar centrolobulillar. No se observa focos de condensación. Tampoco derrame pleural. La opacidad nodular del segmento basal medial del lóbulo inferior derecho descrita en tomografía de enero de 2020 ha disminuido de 10 a 5 mm (imagen 249). Aumento difuso leve de tamaño de la glándula tiroides, con pequeño nódulo hipodenso en el lóbulo derecho. Grandes vasos mediastínicos permeables y de calibre normal. Corazón de tamaño normal, no se observa derrame pericárdico. Reservorio en pared torácica anterior derecha, con extremo de catéter en vena cava superior. No se observaron adenopatías. Pequeña hernia hiatal por deslizamiento. Sin lesiones óseas de carácter agresivo. Signos de mastectomía izquierda.
IMPRESIÓN: Disminución del tamaño de la opacidad nodular del lóbulo inferior derecho. Bocio leve y pequeño nódulo tiroideo derecho. Pequeña hernia hiatal.